Hallazgos:
Árbol tráqueo-bronquial principal permeable. Moderado enfisema centrolobulillar y paraseptal de predominio en lóbulos superiores asociado a tenue vidrio esmerilado adyacente. Bula de 30 mm en segmento apicoposterior de lóbulo superior izquierdo. Tenues opacidades reticulares que comprometen el aspecto posterior de los lóbulos inferiores asociado a algunas bronquiolectasias por tracción. Nódulos sólidos bilaterales, de distribución al azar, el mayor mide 7 mm (imagen 84). Superficie pleural y pericardio sin alteraciones. Corazón normal de trayecto y calibre normal. El tronco de la arteria pulmonar mide 27 mm. Leve ateromatosis aórtica y de vasos supraaórticos. No observo linfonodos mediastínicos mayores a 10 mm. Esqueleto torácico sin lesiones traumáticas ni destructivas. Calcificación puntiforme mamaria derecha.

Impresión diagnóstica:
Enfisema pulmonar moderado asociado a enfermedad pulmonar intersticial, con algunos elementos de fibrosis, posiblemente en relación con hábito tabáquico. Nódulos pulmonares sólidos, de naturaleza indeterminada. Ateromatosis aórtica y de vasos supraaórticos.